Tomografía computada de tórax
Hallazgos: El tronco de la arteria pulmonar presenta un calibre conservado de 24 mm previo a su bifurcación. Al igual que sus ramas principales, lobares y segmentarias no se observan defectos de llene sugerentes de tromboembolismo. Corazón aumentado de tamaño en forma global. Tubo endotraqueal con su extremo distal 2 cm sobre la carina. Han disminuido los focos de condensación en segmentos basales posteriores, sin embargo, se observan nuevos focos de relleno alveolar de distribución peribronquial bilateral. Moderado derrame pleural bilateral.
Impresión diagnóstica: Examen negativo para tromboembolismo pulmonar. Los focos de condensación pulmonar migratorios descritos plantean en primer lugar un origen infeccioso, y como diagnostico diferencial, vasculitis y reacción a drogas.